HALLAZGOS:
Se logra buena opacificación de la arteria pulmonar y sus ramas. Defecto de llene central con dilatación de la rama de la arteria pulmonar para el segmento basal posterior y medial del lóbulo inferior derecho. No se observan otros defectos de llene en el árbol arterial pulmonar. Tronco de la arteria pulmonar mide 25 mm de diámetro. Corazón aumentado de tamaño con relación VD/VI < 1. Marcada dilatación auricular derecha con signos de reflujo del contraste hacia las venas hepáticas. Leve cantidad líquido pericárdico. Grandes vasos mediastínicos de calibre conservado. Escasas placas ateromatosas calcificadas aórticas. No se observan linfonodos mediastínicos aumentados de tamaño. Árbol traqueo-bronquial principal permeable. No se observa imágenes de condensación. Engrosamiento de los septos y tenue opacidad en vidrio esmerilado, como signos de congestión pulmonar. Atelectasias parciales del lóbulo inferior derecho marginadas por tenues opacidades en vidrio esmerilado. Finas bandas atelectásicas basales izquierdas. No se identifican nódulos pulmonares mayores de 5 mm. Moderado derrame pleural derecho. Esqueleto torácico sin lesiones traumáticas ni infiltrativas evidentes. Cambios degenerativos en columna vertebral.

IMPRESIÓN DIAGNÓSTICA:
Tromboembolismo pulmonar de aspecto agudo de ramas segmentarias para el lóbulo inferior derecho. Moderado derrame pleural derecho y atelectasias parciales del lóbulo inferior derecho. Signos de congestión pulmonar. Cardiomegalia global. Leve ateromatosis aórtica.